INFORME DE TC DE TÓRAX
DESCRIPCIÓN DE HALLAZGOS: Tráquea y bronquios principales permeables, de calibre normal. En la región cervical inferior en situación lateral derecho de la tráquea y el esófago se identifica una lesión multilobulada, de paredes finas y contenido aéreo, sin una clara comunicación con la tráquea ni el esófago. Pulmones adecuadamente insuflados. Múltiples focos de condensación asociados a áreas en vidrio esmerilado de predominio periférico, que compromete en todos los lóbulos pulmonares, sin áreas de condensación y con engrosamiento septal con apariencia de empedrado. No se observa derrame pleural ni neumotórax. No se observa linfonodos mediastínicos mayores de 10 mm. Corazón de tamaño normal. No se observa derrame pericárdico. Grandes vasos mediastínicos de trayecto y calibre normal. Placa parietal calcificada en arco aórtico. Esqueleto torácico sin lesiones infiltrativas ni traumáticas evidentes. Nódulo tiroideo hipodenso en el lóbulo derecho, que mide hasta 14 mm. Ascenso del fondo gástrico mediastino posterior.
IMPRESIÓN: Hallazgos descritos son altamente sugerente de neumonía por COVID 19. Lesión multilobulada y contenido aéreo cervical inferior adyacente a traquea y esófago ¿traqueocele?¿Divertículo esofágico? Nódulo tiroideo. Hernia hiatal.